TOMOGRAFÍA COMPUTADA DE TÓRAX
HALLAZGOS: Árbol tráqueo-bronquial principal permeable. Enfermedad pulmonar intersticial difusa caracterizada por patrón reticular periférico e intralobulillar con leve aumento de densidad en vidrio esmerilado en las mismas zonas y algunas bronquiolectasias por tracción. No se observa panalización. La distribución con leve predominio de lóbulos inferiores. Se observan 2 nódulos sólidos de 5 y 7 mm en segmento anterior de lóbulo superior derecho, otro de 8 mm en segmento basal lateral de LID y uno de 5 mm en segmento anterior de LSI. No se observa derrame pleural Grandes vasos mediastínicos de trayecto y calibre normal. Raíz de arteria pulmonar mide 28 mm. Ateromatosis cálcica de arco aórtico y origen de sus principales ramas. Corazón de tamaño normal. Se observan linfonodos mediastínicos levemente aumentadas de tamaño de hasta 10 mm en región paratraqueal.
IMPRESIÓN DIAGNÓSTICA: Signos de enfermedad intersticial sin patrón típico de UIP. En el diagnóstico diferencial se podría mencionar una NSIP o causas secundarias (medicamentos, colagenopatías). Nódulos pulmonares de naturaleza indeterminada.